Tomografía computada de tórax
Hallazgos: Árbol traqueo-bronquial permeable. Pulmones hipoinsuflados. No se observa condensaciones ni nódulos sospechosos. Bandas cicatriciales, disminución de volumen y bronquiectasias en el segmento posterior del lóbulo superior derecho. Leve vidrio esmerilado bibasal mayor derecha asociado a bandas atelectásicas subsegmentarias, leve engrosamiento bronquial y tapones mucosos de los bronquios de los segmentos posteriores del lóbulo superior derecho lóbulo medio, lóbulo inferior derecho e izquierdo. Focos de relleno alveolar bilaterales de predominio peribronquial, en el lóbulo medio y lóbulos inferiores, algunos de morfología nodular. Pequeños linfonodos cisurales. Quiste único de 5 mm en el segmento posterior del lóbulo inferior derecho. Superficie pleural y pericárdico sin alteraciones. Corazón levemente aumentado de tamaño. Calcificaciones de la pared aortica y coronarios. Tronco pulmonar de calibre aumentado, mide 31 mm. Resto de los grandes vasos mediastínicos de calibre y trayecto normal. No se observa linfonodos mediastínicos aumentados de tamaño. Esqueleto óseo sin lesiones traumáticas ni infiltrativas. Espondilosis y osteocondrosis multisegmentaria. Pequeña hernia hiatal por deslizamiento. Hernia Bochladek derecha Quiste renal izquierdo.
Impresión: Focos de relleno alveolar, vidrio esmerilado y leve engrosamiento bronquial de predominio basal con aspecto de un compromiso infeccioso. Cambios cicatriciales y bronquiectasias en el lóbulo superior derecho. Banda atelectásicas subsegmentarias basales. Arteria pulmonar aumentada de calibre.